TC de tórax
Hallazgos: Árbol traqueo-bronquial principal permeable. Con secreciones bronquiales que se movilizan parcialmente con la tos. Engrosamiento parietal de bronquios fuentes y segmentarios. No se observan imágenes de condensación. Atelectasia cicatricial parcial del lóbulo superior izquierdo que compromete en el segmento apico-posterior. Engrosamiento apical de la cisura mayor izquierda. Escaso enfisema centrolobulillar principalmente en lóbulos superiores. Quiste enfisematoso del segmento basal posterior del LII. Nódulo calcificado de 4 mm en segmento apico-posterior, benigno. Se observan múltiples placas pleurales calcificadas de distribución parcheada en ambos hemitórax y ambos diafragmas, la de mayor tamaño mide 17 mm. No se observa derrame pleural. Corazón de tamaño normal. Pericardio sin alteraciones. Grandes vasos mediastínicos de calibre y trayecto conservados. Ateromatosis cálcica de arco aórtico. No se observan adenopatías mediastínicas. Esqueleto torácico sin lesiones destructivas.
Impresión diagnóstica: Hallazgos descritos en la pleura son compatibles con una enfermedad relacionada por asbesto. Leve enfisema pulmonar.